TC de tórax
Descripción de hallazgos: Vía aérea principal permeable. Nódulo sólido de bordes irregulares de 14 mm, con calcificaciones puntiformes en su espesor, ubicado en el segmento basal del lóbulo inferior derecho (imagen 271), contacta la superficie pleural. No se identifica imágenes de condensación. No se observa derrame pleural. Grandes vasos mediastínicos permeables, la aorta ascendente mide 39 mm. Ateromatosis calcificada aórtica. Corazón de tamaño normal. Ateromatosis calcificada de arterias coronarias. No se identifica derrame pericárdico. No se reconoce de adenopatías mediastínicas. Densidad ósea disminuida. En el cuerpo vertebral de T12, se identifica una imagen focal bien definida con trabeculado en su espesor, compatible con hemangioma. No se identifican lesiones infiltrativas. Masa sólida renal izquierda heterogénea y parcialmente exofítica ubicada en el aspecto anterior, concordante con el antecedente. Leve hidroureteronefrosis y engrosamiento ureteral ipsilateral, asociado a tenues cambios inflamatorios circundantes. Dos cálculos de hasta 11 mm en el riñón izquierdo, no obstructivos. Quiste renal derecho de 6 mm Bosniak I.
Impresión: Nódulo pulmonar basal derecho, sospechoso de una lesión neoplásica. Ateromatosis calcificada aórtica y de vasos coronarios.